Informe de TC de tórax
Antecedentes: Obs tromboembolismo pulmonar.
Hallazgos: En el territorio vascular pulmonar no se observan defectos de llene que sugieran trombos. El tronco de la arteria pulmonar mide 28 mm. Corazón de tamaño normal. La relación VD - VI es menor de 1. Aorta torácica de trayecto y calibre conservado. Tráquea y bronquios permeables, de calibre normal. No se observan focos de condensación. Bandas atelectásicas subsegmentarias basales posteriores bilaterales. No se observa derrame pleural. Linfonodos hiliares y mediastínicos de tamaño normal. Pequeña hernia hiatal por deslizamiento. Fracturas costales derechas. Alteración del trabeculado óseo del esternón.
Impresión diagnóstica: Examen sin hallazgos sugerentes de tromboembolismo pulmonar.